TC de tórax
Hallazgos: Árbol traqueo-bronquial principal permeable. No se observan imágenes de condensación. Atelectasia subsegmentaria del lóbulo medio y bandas atelectásicas subsegmentaria en ambos lóbulos superiores e inferiores. Masa de 12cm x 9 cm que compromete el mediastino anterosuperior, medio y el hilio pulmonar derecho y que se extiende hacia la base del cuello, de contornos irregulares, con efecto de masa caracterizado por desplazamiento y compresión de la vía aérea y de estructuras vasculares venosas adyacentes, principalmente la vena cava superior y la vena ácigos. Leve derrame pleural bilateral, mayor a derecha, con una densidad de hasta 4 UH. No se observa derrame pericárdico. Corazón de tamaño normal. Grandes vasos mediastínicos de calibre y trayecto normales, con placas de ateromas en el arco aórtico, origen de los vasos supraaórticos y en las arterias coronarias. Múltiples adenopatías mediastínicas en estrecha relación con la lesión masiforme descrita. Esqueleto torácico sin lesiones traumáticas ni infiltrativas evidentes.
Impresión: Lesión neoplásica que impresiona de origen mediastínico, con compromiso del mediastino antero-superior, medio y del hilio pulmonar a derecha. Leve derrame pleural bilateral. Ateromatosis aortocoronaria.